TC de tórax
Hallazgos: Árbol tráqueo-bronquial principal permeable. Pequeño bronquio traqueal superior derecho, con imagen de impactación mucosa del parenquima distal. Grandes vasos mediastínicos de trayecto y calibre normal. Pulmones bien insuflados. Múltiples opacidades en vidrio esmerilado en ambos campos pulmonares de predominio peribroncovascular, asociadas a engrosamiento de paredes bronquiales y bronquiolares. 3 pequeños nódulos no mayores de 2 mm, uno de ellos calcificado en el pulmón derecho. No se observa derrame pleural. No se observa linfonodos mediastínicos aumentados de tamaño. Corazón de tamaño normal.
Impresión: Las alteraciones visibles en el parénquima pueden corresponder a una infección viral o por germen oportunista. Otra posibilidad es que corresponda a manifestación de toxicidad a drogas. Diminuto bronquio traqueal.